Tomografía computada de tórax

Hallazgos:
Condensación basal posterior bilateral asociado a leve derrame pleural. En el resto del parénquima pulmonar no se observan alteraciones. Grandes vasos de configuración y calibre conservado. Corazón de tamaño normal. No se observa derrame pericárdico.